Informe de TC de tórax

Descripción de hallazgos:
Se logra adecuado contraste a nivel de arteria pulmonar y ramas segmentarias. No se observan defectos de llene sugerentes de trombos. Arteria pulmonar a nivel de la bifurcación de calibre normal. Cámaras cardiacas de tamaño normal, sin desviación de septo y con relación VD/VI menor a 1. Árbol tráqueo-bronquial principal permeable. Grandes vasos mediastínicos de trayecto y calibre normal. Pulmones bien insuflados, sin imágenes de condensación No se observa derrame pleural. No se observa linfonodos mediastínicos aumentados de tamaño. Calcificaciones asociados a engrosamiento nodular de pleura basal izquierda. Hígado pequeño de contorno irregularcon una lesión focal en el segmento 7 de3,8 cm

Impresión:
Examen negativo para tromboembolismo pulmonar. Placa pleural basal izquierda. Daño hepático crónico con lesión focal que debe ser caracterizada con resonancia magnética